Tomografía computada de tórax
Descripción de hallazgos: Vía aérea principal permeable. Leve engrosamiento bronquial difuso bilateral. Finas opacidades periféricas en los segmentos posteriores de ambos campos pulmonares de aspecto gravitatorio dependientes (desaparecen en decúbito prono). Se observan algunos nódulos pulmonares bilaterales, entre los cuales destaca: nódulo sólido de 5 mm en el segmento basal lateral del lóbulo inferior derecho (imagen 190, adquisiciones en prono) y un nódulo subsólido de 5 mm en segmento posterior de lóbulo superior derecho (imagen 58, adquisiciones en prono). Atelectasias subsegmentarias bibasales. No se observa derrame pleural. Pequeño nódulo calcificado de 4 mm pleural posterior derecho. Corazón de tamaño normal. No se observa derrame pericárdico. Grandes vasos mediastínicos presentan calibre normal. Ateromatosis parcialmente calcificada de aorta y vasos supraaórticos, con una placa hipodensa en el segmento proximal de la arteria subclavia izquierda que determina una estenosis de aproximadamente un 30% del lumen. No se observa linfonodos mediastínicos aumentados de tamaño. Esqueleto torácico sin lesiones infiltrativas. Hemangioma del cuerpo vertebral de L1. Cambios degenerativos multisegmentarios de la columna dorsolumbar y calcificación del ligamento longitudinal anterior. Nódulos tiroideos bilaterales hipodenso de hasta 4 mm.
Impresión: Nódulos pulmonares bilaterales, de naturaleza indeterminada. Ateromatosis parcialmente calcificada aórtica y de vasos supraaórticos.